TC de tórax
Hallazgos: Se ha instalado tubo endotraqueal, con extremo distal a 33 mm de la carina. Atelectasia obstructiva del LII y gran parte del LSI, con tapón mucoso ocluyendo el lumen distal del bronquio fuente izquierdo. Árbol traqueo-bronquial derecho permeable. Casi han desaparecido las opacidades en vidrio esmerilado pulmonares derechas, presentes en examen previo. No se observan nódulos pulmonares mayores a 3 mm. Atelectasias posteriores subsegmentarias en el LID. Corazón y grandes vasos mediastínicos lateralizados a izquierda. Derrame pericárdico leve a moderado, de mayor cuantía que en examen previo. Catéter venoso central izquierdo con extremo distal posicionado en VCS. No se observan linfonodos mediastínicos aumentados de tamaño.
Impresión: Atelectasia obstructiva casi completa del pulmón izquierdo. Derrame pericárdico de mayor cuantía que en estudio anterior.